Tomografía computada de tórax

Descripción de hallazgos:
Tráquea y árbol bronquial principal permeables. No se observan focos de condensación, ni nódulos sospechosos. Se mantienen sin cambios significativos los quistes aéreos bilaterales, de predominio basal. Tenues opacidades subpleurales en vidrio esmerilado en áreas dependientes del pulmón que se modifican con el decúbito. No se observa derrame pleural ni neumotórax. Corazón de tamaño normal. Calcificaciones de las coronarias. Grandes vasos mediastínicos de calibre y trayecto conservados. El tronco y arteria pulmonar mide 26 mm. Ateromatosis calcificada de la aorta descendente. No se observan linfonodos mediastínicos aumentados de tamaño. Leve dilatación del esófago, con nivel hidroaéreo en su lumen. Pequeña hernia hiatal. Espondilosis y osteocondrosis dorsal. Foco de enostosis en el décimo arco costal derecho. No se observan lesiones óseas de aspecto agresivo.

Impresión diagnóstica:
Enfermedad pulmonar quística estable respecto a estudios previos. Ateromatosis aórtica.